Descripción de hallazgos: Examen espirado y con artefactos de movimiento respiratorio, lo que deteriora la calidad de las imágenes. En estas condiciones: Tráquea y bronquios principales permeables, sin secreciones endoluminales. Pulmones presentan engrosamiento liso de los septos interlobulillares asociado a aumento de la atenuación en vidrio esmerilado de lóbulos superiores y más confluyentes en ambas bases pulmonares, con algunos focos de relleno alveolar en los segmentos posteriores de LSD y LID. Bandas atelectásicas basales. Derrame pleural leve bilateral, mayor a derecha. Grandes vasos mediastínicos de calibre y trayecto conservado. Ateromatosis difusa de la aorta intratorácica, con placas predominantemente hipodensas y una ulcerada en arco aortico distal. Linfoadenopatía paratraqueal derecha de hasta 10 mm. Silueta cardíaca aumentada de tamaño, con aurícula prominente, mide 54 mm diámetro AP. Ateromatosis coronaria. Stent en territorio DA con contrasta a distal. Esófago con sonda enteral en su interior. Fractura con acuñamiento anterior de vertebra T10. Espondilosis multisegmentaria.
Impresión diagnóstica: Enfermedad pulmonar difusa con patrón en vidrio esmerilado y focos de condensación, posiblemente de naturaleza inflamatoria infecciosa con componente congestivo asociado. Derrame pleural bilateral leve. Ateromatosis aorto - coronaria. Fractura con acuñamiento anterior de vertebra T10.